TOMOGRAFÍA COMPUTADA DE TÓRAX
HALLAZGOS: Tráquea y bronquios principales permeables, de calibre normal. Pulmones adecuadamente insuflados. No se observa focos de condensación, derrame pleural, nódulos ni neumotórax. No se observa linfonodos mediastínicos mayores de 10 mm. En el paquete adiposo epipericárdico derecho se identifica un nódulo con de densidad partes blandas, sin realce significativo con contraste, de bordes bien definidos, que contacta al diafragma y que mide 15 mm en su diámetro mayor. Corazón de tamaño conservado, con relación de las cámaras cardiacas VD/VI < 1. Sin derrame pericárdico. Tronco de la arteria pulmonar de 27 mm de diámetro. No se observan defectos de llene en el árbol arterial pulmonar compatibles con trombos. Aorta de trayecto y calibre normal, con adecuado grosor de su pared del segmento visible los troncos supraaórticos es permeable, sin áreas de estenosis ni engrosamiento parietal, en especial las arterias subclavias se ven bien representadas. Leve ateromatosis parcialmente calcificada, en arco aórtico y aorta descendente. Esqueleto torácico sin lesiones infiltrativas ni traumáticas evidentes. Discopatía degenerativa de columna dorsal.
IMPRESIÓN DIAGNÓSTICA: Nódulo en el epipericárdico derecho indeterminado, sin variación respecto al informe previo. Ateromatosis leve de la aorta torácica.